Hallazgos: Examen técnicamente adecuado, con buen realce con nivel contraste del tronco pulmonar y sus ramas. Tronco pulmonar permeable de calibre conservado, sobre ramas principales y segmentarias también se observan permeables. Dilatación aneurismática de la aorta ascendente de hasta 38 mm de diámetro. placas de ateroma calcificadas aórtica y subclavia izquierda, sin estenosis infiltrativa. Extensa ateromatosis calcificada coronaria. Corazón aumentado de tamaño, a expensas del atrio izquierdo. Adecuada relación VD/VI. No se observan linfonodos mediastínicos, hiliares ni axilares. A aumento de tamaño. No se identifica derrame pleural ni pericárdico. Tráquea y bronquios principales permeables. Traqueocele posterolateral derecho, sin cambios. No se identifican focos de condensación. Pequeño nódulo calcificado de 4 mm en lóbulo superior derecho, de aspecto benigno, sin cambios. Engrosamiento septal bibasal, mayor a derecha. Enfisema paraseptal leve y centrolobulillar predominantemente, de moderada cuantía, similar a estudio previo. No se identifican lesiones óseas traumáticas ni infiltrativas.
Impresión: Examen sin evidencia actual de tromboembolismo pulmonar. Signos de congestión pulmonar. Cardiomegalia. Dilatación aneurismática de la aorta ascendente. Ateromatosis aórtica, coronaria y de los vasos supraaórticos.